Descripción de hallazgos:
Examen técnicamente adecuado, con buena opacificación de la arteria pulmonar y sus ramas. No se observan defectos de llene en el árbol arterial pulmonar compatibles con trombos. Tronco de la arteria pulmonar de 34 mm de diámetro. Corazon aumentado de tamaño, con relación VD/VI < 1. Aorta toracica de calibre y trayecto normales. Ateromatosis cálcica de aorta. Linfonodos mediastínicos prominentes de hasta 7 mm en relacion al grupo pre-vascular. Adenopatias hiliares derechas. No se observa derrame pleural. Pericardio sin alteraciones. Árbol traqueo-bronquial principal permeable. No se observan focos de condensacion ni nódulos de aspecto sospechoso. Áreas parcheadas de atenuación en mosaico, de predominio en los lóbulos inferiores Tenue patron reticular fino peribroncovascular asociado a broquiectasias a nivel de la lingula que impresionan corresponder a cambios residuales. Formaciones quísticas de distintos tamaños, distribuidos al azar bilaterales, sin cambios significativos. Esqueleto torácico sin lesiones traumáticas ni infiltrativas evidentes.

Impresión:
Examen sin evidencias actuales de tromboembolismo pulmonar. Aumento de calibre del tronco de la arteria pulmonar asociaodo a patron de mosaico de perfusion que impresiona estar en contexto de hipertension pulmonar. Cardiomegalia Ateromatosis cálcica de aorta. Enfermedad pulmonar quistica, sin cambios significativos.